Tomografía computada de tórax
Hallazgos: Arbol tráqueo bronquial principal permeable. Pulmones adecuadamente insuflados, sin imágenes de condensación. En el segmento posterior del lóbulo superior derecho se aprecia nódulo sólido, ligeramente lobulado, que mide 6 mm de diámetro mayor. Superficies pleurales y pericardio sin alteraciones. Corazón de tamaño normal. Grandes vasos mediastinicos de trayecto y calibre normales. No se observan linfonodos mediastínicos aumentados de tamaño. Esqueleto torácico sin lesiones.
Impresión diagnóstica: Nódulo pulmonar sólido en el segmento posterior del lóbulo superior derecho, de naturaleza indeterminada.